TC de tórax
Hallazgos: Árbol traqueobronquial principal permeable. No se observan imágenes de condensación ni nódulos. Superficies pleurales y pericardio sin alteraciones. Corazón de tamaño normal. Grandes vasos mediastínicos de trayecto y calibre conservados. No se observa linfonodos mediastínicos de tamaño normal. Esqueleto torácico sin lesiones de aspecto infiltrativo.
Impresión diagnóstica: Examen sin evidencia de diseminación de primario conocido en el tórax.